TC de tórax

Hallazgos:
Examen técnicamente adecuado, con buena opacificación de la arteria pulmonar y sus ramas. No se observa defectos de llene en el árbol arterial pulmonar compatibles con trombos. Tronco de la arteria pulmonar aumentado de calibre, mide 35 mm de diámetro. Cámaras cardiacas de tamaño conservado, con relación VD/VI < 1. Vasos supraaórticos elongados. Grandes vasos mediastínicos de calibre habitual. Leve ateromatosis cálcica en el origen de la arteria subclavia izquierda. Adenopatías paratraqueales superiores e inferiores derechas, paraaórtica, subcarinales e hiliares bilaterales de hasta 12 mm. Superficies pleurales y pericardio sin alteraciones. Árbol traqueo-bronquial principal permeable. Múltiples focos parcheados en vidrio esmerilado de distribución predominantemente periférica, con engrosamiento septal constituyendo patrón “en empedrado”, y asociados a pequeños focos de condensación, que comprometen todos los lóbulos pulmonares. Esqueleto torácico sin lesiones de aspecto agresivo. Cambios degenerativos y desviación escoliótica de la columna dorso-lumbar. Al menos 3 hernias en la línea media de la pared abdominal anterior, con contenido adiposo y sin signos de complicación.

Impresión:
Examen sin evidencia de tromboembolismo pulmonar. Hallazgos altamente sugerentes de neumonía por COVID-19. Adenopatías mediastínicas e hiliares, de aspecto reactivo. Dilatación del tronco de la arteria pulmonar, que puede estar en contexto de hipertensión pulmonar. Ateromatosis de troncos supraaórticos. Hernias de la línea media de la pared abdominal, sin signos de complicación.